Tomografía computada de tórax

Hallazgos:
Vía aérea principal permeable. Engrosamiento del intersticio peribroncovascular y septos lisos en el lóbulo medio e inferior derecho asociado a áreas en vidrio esmeriliado y algunos focos de relleno alveolar. Atelectasia subsegmentaria y condensación en la língula. Pequeños nódulos centrolobulillares en segmento basal posterior del lóbulo inferior izquierdo. Nódulos calcificados en el segmento basal lateral del LID (I: 215), apical del LII (I: 144) y en los segmentos apicales de ambos lóbulos superiores (imágenes y ), de aspecto benigno. Leve derrame pleural derecho. No se observa derrame pericárdico. Corazón aumentado de tamaño. El tronco de la arteria pulmonar mide 36 mm de diámetro. Leve dilatación de la aorta ascendente, mide hasta 46 mm de diámetro. Calcificaciones en la válvula aórtica y orejuela izquierda. Válvula mitral protésica. Electrodo epicárdicos abandonado. Ateromas calcificados en el arco aórtico y arterias coronarias. No se observa linfonodos mediastínicos mayores a 10 mm. No se identifica lesiones óseas traumáticas ni infiltrativas. Suturas de esternotomía continuas, bien alineadas.

Impresión:
Focos de relleno alveolar en el LM, LID y língula que impresionan de origen infeccioso. Leve derrame pleural derecho. Signos de edema intersticial basal. Cardiomegalia. Calcificaciones en la válvula aórtica. Signos de hipertensión pulmonar.